Hallazgos:
Árbol traqueo bronquial principal permeable. No se observan focos de condensación, derrame pleural, ni neumotórax. Estabilidad del nódulo sólido espiculado ubicado en el lóbulo superior izquierdo el que mide 16 mm de diámetro mayor, comprometiendo algunos bronquios subsegmentarios hacia el ápice pulmonar. La masa peribroncovascular del lóbulo superior derecho que compromete bronquios superiores tampoco presenta cambios significativos, mide 37 mm. Persisten nódulos subpleurales bilaterales sin cambios significativos, con respecto a examen previo. Se observa leve aumento de tamaño del nódulo adyacente a la cisura menor a derecha, actualmente mide 3,5 mm (antes 2mm) No se observan linfonodos mediastínicos aumentados de tamaño. Grandes vasos mediastínicos de calibre habitual. La aorta ascendente mide 26 mm y el tronco de la arteria pulmonar mide 22 mm. Corazón de tamaño normal. No se observa derrame pericárdico. Estabilidad de las lesiones escleróticas de la columna vertebral, esternón y costales. Nódulo tiroídeo izquierdo de 13 mm heterogéneo, estable.

Impresión:
Control de cáncer de pulmón con un nódulo izquierdo y masa pulmonar derecha, estables respecto a examen previo. Pequeños nódulos subpleurales bilaterales, uno de ellos paracisural derecho con minimo crecimiento. Lesiones óseas escleróticas sin cambios. Nódulo tiroídeo izquierdo.